TOMOGRAFÍA COMPUTADA DE TÓRAX

HALLAZGOS:
Arbol tráqueo bronquial principal permeable. En el parénquima pulmonar llama la atención la presencia de una lesión quística de 12 mm. en el lóbulo superior derecho. Se observa nódulos calcificados a nivel del segmento medial del lóbulo medio, advirtiéndose tres nódulos de 3-4 mm., uno de ellos adosado a la pleura por el lado mediastínico. No hay derrame pleural. Fenómenos atelectásicos en la porción dependiente de ambos lóbulos inferiores. No observo adenopatías mediastínicas. La aorta y la arteria pulmonar son de calibre normal. Corazón de tamaño normal. No observo derrame pericárdico. La arteria pulmonar es de calibre normal, siendo sus ramas permeables hasta el nivel subsegmentario.

IMPRESIÓN DIAGNÓSTICA:
Sin evidencias de tromboembolismo pulmonar actual. Pequeños nódulos pulmonares de aspecto indeterminado.